Informe de TC de tórax
Hallazgos: Se obtuvo adecuada representación del tronco y las ramas de la arteria pulmonar, no observando defectos de llene hasta el nivel segmentario. En el parénquima pulmonar se advierte la presencia de numerosos nódulos de distintos tamaños, compatibles con implantes secundarios, el de mayor tamaño se ubica en el segmento lateral del lóbulo medio y mide 9.4 mm. No observo áreas de condensación pulmonar parenquimatosa. Derrame pleural bilateral, mayor a derecha, donde es de moderada cuantía, alcanzando un espesor de 4 cm, no se observa realce ni engrosamiento de las hojas pleurales. Atelectasia pasiva del lóbulo inferior derecho. Corazón de tamaño normal. Derrame pericárdico laminar. No observo adenopatías mediastínicas.
Impresión diagnóstica: Sin evidencias de tromboembolismo pulmonar actual. Múltiples lesiones pulmonares parenquimatosas compatibles con implantes secundarios. Derrame pleural bilateral mayor a derecha. Atelectasia pasiva del lóbulo inferior derecho.